Informe de TC de tórax

Antecedentes:
Cáncer de ovario etapa III. Se compara con examen de noviembre de 2018.

Hallazgos:
Vía aérea principal permeable, con secreciones en la tráquea. No se observa focos de condensación ni nódulos pulmonares. Bandas atelectásicas bibasales y tenues opacidades en vidrio esmerilado en los lóbulos inferiores, que pudieran ser hipoventilatorias. Mínimo enfisema pulmonar paraseptal. Superficie pleural lisa, sin derrame. Grandes vasos mediastínicos permeables y de calibre conservado. Placas de ateroma parcialmente calcificadas aórticas y en arteria subclavia izquierda, algunas de superficie ulcerada en la aorta descendente. Corazón de tamaño normal, sin derrame pericárdico. Linfonodos mediastínicos e hiliares normales. Esqueleto torácico sin lesiones de aspecto agresivo. Foco de enostosis en cuerpo vertebral dorsal medio.

Impresión:
Sin evidencia de diseminación torácica. Ateromatosis aórtica.